Hallazgos: Árbol traqueo-bronquial principal permeable. Pequeña imagen de densidad aérea de hasta 5 mm, adyacente a la pared posterior del bronquio fuente izquierdo, sin clara comunicación con el árbol bronquial, que puede corresponder a un pequeño divertículo. No se observan imágenes de condensación. Nódulo calcificado de 3 mm en el segmento basal posterior del lóbulo inferior derecho, benigno. No se observa derrame pleural. Corazón de tamaño normal. Laminar cantidad de líquido pericárdico. Grandes vasos mediastínicos de trayecto y calibre normales. Leve Ateromatosis cálcica aórtica. No se observan linfonodos mediastínicos aumentados de tamaño. Esqueleto torácico sin lesiones traumáticas ni infiltrativas evidentes.
Impresión: Sin hallazgos sugerentes de enfermedad por IgG4 en el tórax. Leve derrame pericárdico.